Tomografía computada de tórax
Hallazgos: Árbol traqueo bronquial principal permeable. Engrosamiento bronquial y fenómenos de impactación mucosa en vía aérea periférica. Parénquima pulmonar sin imágenes de condensación ni nódulos mayores a 4 mm. Enfisema centrolobulillar bilateral, mayor en el segmento superior del LII. En el segmento superior del LII, se observan tenues opacidades en vidrio esmerilado, asociadas a atelectasias subsegmentarias. Derrame pleural de leve cuantía bilateral, asociado a atelectasias bibasales. Corazón de tamaño normal. No se observa derrame pericárdico. Grandes vasos mediastínicos de trayecto y calibre normales. Placas de ateroma parietales de la aorta. No se observan linfonodos mediastínicos mayores de 10 mm. Engrosamiento parietal irregular del segmento distal del esófago y de la unión gastroesofágica asociado a algunos linfonodos paraesofágicos menores de 10 mm. Hernia hiatal por deslizamiento. Esqueleto torácico sin lesiones destructivas.
Impresión: Engrosamiento parietal esofágico distal y de la unión gastroesofágica de aspecto neoplásico asociado a linfonodos regionales. Derrame pleural bilateral leve con atelectasia bibasal. Enfisema pulmonar. Hernia hiatal por deslizamiento. Ateromatosis aórtica.